INFORME DE TC DE TÓRAX
HALLAZGOS: Aorta torácica La válvula presenta morfología tricúspide, con extensa calcificación y engrosamiento de sus velos. La cuantificación de calcio en la válvula aórtica de 1540 unidades. Válvula aórtica bicúspide con rafe calcificado entre velo no coronario y derecho Medidas (mm): Anillo : diámetros 29,1 por 22,3 Área 487 mm² Perímetro 81 Distancia tronco izquierdo -anillo : 12 Distancia c. derecha - anillo : 16 Senos de Valsalva 36 Unión sino-tubular 28 Aorta ascendente 37 Ángulo estimado para mejor proyección de trabajo: Oblicua anterior derecha 20°, caudal 2° Arterias coronarias de origen convencional, sin lesiones obstructivas proximales, con placas de ateroma calcificadas. Aorta abdominal Presenta un diámetro máximo de 20 mm, y un diámetro mínimo de 15 mm calcificacion: Moderado Los grandes vasos (tronco celíaco, arterias mesentéricas superior e inferior, y arterias renales) se encuentran permeables, con placas ateromatosas. No se demostró placas aorticas ulceradas. Aneurisma de pared parcialmente trombosada, fusiforme de ambas arteria ilíacas comunes Arterias ilíacas diámetro mínimo (mm.) Derecha Iliaca común : 8 Iliaca externa : 8 Femoral común : 7.5 Izquierda Iliaca común : 10 Iliaca externa : 9 Femoral común : 8 Tortuosidad severa de ambas arterias ilíacas mayor izquierda. Calcificación moderada severa de ambas ilíacas comunes y externas. Otros hallazgos: Tortuosidad severa de la aorta descendente torácica. Placas de ateroma de superficie irregular en el arco aórtico. Marcapaso con caja en pared torácica superior izquierda, extremo de electrodo en la región apical del VD. Hernia inguinal bilateral, que contiene asas intestinales, sin evidencia de complicación. Aumento de volumen prostático.
IMPRESIÓN DIAGNÓSTICA: Accesos vasculares iliofemorales de amplitud suficiente, con tortuosidad severa de ambas ilíacas. Angulación de la aorta torácica descendente.